Hallazgos:
Árbol bronquial permeable. Condensación con broncograma aéreo asociada a áreas de vidrio esmerilado y árbol en brote en el segmento posterior del lóbulo superior derecho, Banda atelectasica en el segmento basal lateral del lobulo inferior izquierdo. Nódulo de 3.5 mm en el segmento apicoposterior del lobulo superior izquierdo. No se observa derrame pleural ni pericardico. No se observa linfonodos mediatinicos mayores de 10 mm de diámetro. Corazón y grandes vasos mediastínicos de tamaño normal. Esófago de calibre conservado.

Impresión:
Neumonia en el segmento posterior del lobulo superior derecho. Pequeña atelectasia en lobulo inferior izquierdo. Nódulo en segmento apicoposterior del lobulo superior izquierdo de naturaleza indeterminada